TC de tórax

Hallazgos:
Artefacto de movimiento respiratorio y pulmones poco insuflados lo que limita la interpretación del examen. Examen técnicamente adecuado, con buena opacificación de la arteria pulmonar y sus ramas. No se observa defectos de llene en el árbol arterial pulmonar compatibles con trombos. Tronco de la arteria pulmonar mide 33 mm de diámetro. Aumento de tamaño de las cámaras cardíacas derecha, principalmente de la aurícula. Grandes vasos mediastínicos sin alteraciones. Adenopatías cervicales bajas y axilares de hasta 14 mm. no se identifica adenopatías mediastínicas. Severo derrame pericárdico. Derrame pleural bilateral leve a derecha y laminar a izquierda. Árbol traqueo-bronquial principal permeable. Pulmones hipoinsuflados, no observo imágenes de condensación ni nódulos pulmonares sospechosos. Esqueleto torácico sin lesiones traumáticas ni infiltrativas evidentes. Nódulos tiroideos bilaterales de hasta 13 mm

Impresión:
Examen sin evidencias de tromboembolismo pulmonar. Signos de hipertensión pulmonar caracterizados por dilatación del tronco de la arteria pulmonar y aumento de tamaño de las cámaras cardíacas derechas. Severo derrame pericárdico. Derrame pleural bilateral y leve derecha y laminar a izquierda. Adenopatías cervicales bajas y axilares. Nódulos tiroideos bilaterales.